Informe de TC de tórax

Hallazgos:
Aorta y arteria pulmonar de calibre normales. Calcificaciones severas en arterias coronarias. No observo adenopatías mediastínicas. La tráquea, y vía aérea central, permeables. Los pulmones se ven hipoinsuflados, con bandas atelectásicas bilaterales, no se demostró nódulos pulmonares sospechosos.

Impresión diagnóstica:
Cardiopatía coronaria. No observo evidencia de diseminación torácica de primario conocido.